TC de tórax
Descripción de hallazgos: Vía aérea principal permeable. No se observa focos de condensación ni nódulos pulmonares de carácter sospechoso. Nódulo calcificado subpleural en el lóbulo superior derecho, benigno. Bandas parenquimatosas en los aspectos posteriores de ambos pulmones, posiblemente hipoventilatorias. No se observa derrame pleural. Tiroides aumentada de tamaño, con un nódulo heterogéneo en el lóbulo derecho de aproximadamente 10 mm. Grandes vasos mediastínicos permeables y de calibre normal. Corazón de tamaño normal. No se observa derrame pericárdico. Adenopatías supraclaviculares izquierdas, mediastínicas paratraqueales superiores derechas y paratraqueales inferiores bilaterales, subcarinales, hiliares y axilares bilaterales de hasta 15 mm en el eje menor en el grupo subcarinal. Sin lesiones óseas de carácter agresivo.
Impresión: Adenopatías supraclaviculares, mediastínicas, axilares e hiliares bilaterales. Bocio y nódulo tiroideo derecho.